TOMOGRAFÍA COMPUTADA DE TÓRAX

ANTECEDENTES CLÍNICOS:
EPOC tabáquico. Tromboembolismo pulmonar en agosto de 2018. Obs tromboembolismo pulmonar crónico. Neumonía cavitada.

HALLAZGOS:
El tronco de la arteria pulmonar mide 29 mm. Disminución de calibre de arterias segmentarias para el lóbulo medio y menor diámetro de arterias para segmentos basal anterior y medial. En la arteria común para estos segmentos se observa un defecto de llene periférico. También se observa un defecto de llene en la bifurcación de arteria para los segmentos basal posterior y lateral derecho. Disminución de calibre de arteria para el segmento apicoposterior izquierdo, pequeño defecto de llene marginal en la arteria principal izquierda. Defecto de llene para arteria subsegmentaria posterior y segmento basal anteromedial. No se observa contraste en arteria para el segmento lingular superior. Corazón aumentado de tamaño a expensas de las cavidades derechas con engrosamiento trabecular y de la banda moderadora. Desviación del tabique interauricular a izquierda. Aorta torácica de trayecto y calibre normal. Tráquea y bronquios permeables. Enfisema pulmonar descrito previamente. Ha aumentado de la condensación del lóbulo medio y en la imagen excavada, actualmente la condensación mide 7 cm y la región excavada 4,1 cm con un pequeño nivel hidroaéreo. En las regiones posteriores de los lóbulos inferiores persiste condensación y atelectasia sin cambios. Leve derrame pleural bilateral. Estructura ósea sin lesiones destructivas o infiltrativas.

IMPRESIÓN DIAGNÓSTICA:
Hallazgos compatibles con tromboembolismo pulmonar crónico. Signos de sobrecarga de cavidades derechas. Condensación excavada en el lóbulo medio, de mayor extensión que en estudio previo. Condensación y atelectasias posteriores bilaterales sin cambios. Leve derrame pleural bilateral.